Tomografía computada de tórax

Hallazgos:
Árbol tráqueo-bronquial principal permeable. Grandes vasos mediastínicos de trayecto y calibre normal. Leve prominencia del tronco de la arteria pulmonar. Pulmones adecuadamente insuflados, sin imágenes de condensación ni nódulos. No se observa derrame pleural. No se observa linfonodos mediastínicos aumentados de tamaño. No se observa neumomediastino. Corazón de tamaño normal.

Impresión:
Leve prominencia del tronco de la arteria pulmonar a valorar en el contexto clínico del paciente. Resto del examen sin hallazgos patológicos.